Informe de TC de tórax
Descripción de hallazgos: Árbol traqueo-bronquial principal permeable. Tubo endotraqueal con extremo distal en bronquio principal derecho. Focos de condensación- atelectasia que compromete los segmentos apical y anterior del lóbulo superior derecho y atelectasia completa del lóbulo inferior izquierdo. No se identifican nódulos sospechosos. No se observa derrame pleural Corazón de tamaño normal. No se aprecia derrame pericárdico Grandes vasos mediastínicos de trayecto y calibre normales. No se observan linfonodos mediastínicos aumentados de tamaño. Esqueleto torácico sin lesiones.
Impresión: Foco de condensación - atelectasia bilaterales que pueden estar en el contexto de neumonía aspirativa.